Tomografía computada de tórax

Descripción de hallazgos:
No se observan defectos de llene en el árbol arterial pulmonar compatibles con trombos. Tronco de la arteria pulmonar mide 35 mm de diámetro. Cámaras cardíacas de tamaño conservado, con relación VD/VI menor a uno. Calcificaciones en arterias coronarias. La aorta ascendente mide 41 mm de diámetro. Ateromatosis de la aorta y troncos supraaórticos. No se observa derrame pleural ni pericárdico. No se observan linfonodos mediastínicos aumentados de tamaño. Árbol tráqueo-bronquial principal permeable. Tenue patrón en mosaico bilateral. Pequeño nódulo de 7 mm paracisural mayor derecho. Nódulo calcificado de 5 mm basal izquierdo. Fenómenos atelectásicos bibasales. No se observan lesiones óseas traumáticas ni destructivas.

Impresión:
Examen sin evidencias de tromboembolismo pulmonar. Dilatación de la arteria pulmonar que puede estar en contexto de hipertensión pulmonar. Nódulo pulmonar paracisural derecho, indeterminado. Dilatación de aorta ascendente. Ateromatosis aortocoronaria y de troncos supraaórticos.